TC de tórax

Hallazgos:
Examen limitado por artefacto de movimiento. Árbol traqueo-bronquial principal permeable. Pulmones adecuadamente insuflados, sin imágenes de condensación. No se observan nódulos sospechosos. Bronquiectasias cilíndricas y quísticas aisladas en el LII. Superficies pleurales y pericardio sin alteraciones. Corazón de tamaño normal. Grandes vasos mediastínicos de trayecto y calibre normales. El tronco de la arteria pulmonar mide 24 mm. Tenues calcificaciones parietales en arco aórtico y en válvula aórtica. Linfonodos paracardiacos levemente aumentados de tamaño, menores de 10 mm. Esqueleto torácico sin lesiones traumáticas ni infiltrativas evidentes.

Impresión diagnóstica:
Linfonodos paracardiacos levemente aumentados de tamaño Bronquiectasias aisladas en el LII.